TC de tórax

Hallazgos:
Árbol traqueo-bronquial principal permeable. Pulmones adecuadamente insuflados, sin imágenes de condensación ni nódulos mayores de 5 mm. Nódulo pericisural izquierdo de morfología triangular, de 4 mm, compatible con linfonodo intrapulmonar. Mínimo enfisema centrolobulillar y paraseptal. Superficies pleurales y pericardio sin alteraciones. Corazón de tamaño normal. Grandes vasos mediastínicos de trayecto y calibre normales. Calcificaciones parietales del arco aórtico. No se observan linfonodos mayores de 10 mm. Nódulo tiroideos hipodensos, de 7 mm a izquierda y 3 mm a derecha. No se observa lesiones óseas destructivas ni infiltrativas.

Impresión:
Examen sin evidencias de diseminación torácica. Nódulos tiroideos.